TC DE TÓRAX
HALLAZGOS: Tráquea y bronquios principales permeables. Pulmones bien insuflados. No se observa focos de condensación. Cuatro pequeños nódulos menores de 5 mm en el lóbulo superior derecho, sin variaciones. Nódulo de 4 mm en segmento anteromedial de lóbulo inferior izquierdo, sin variaciones. Pequeña banda densa paracisural de aspecto cicatricial en el lóbulo inferior izquierdo. No se observa derrame pleural. No se identifican linfonodos mediastínicos mayores de 10 mm de diámetro. Aorta de calibre normal. Corazón de tamaño normal. Grandes vasos sin alteraciones.
IMPRESIÓN: Examen sin evidencia de diseminación intratorácica. Nódulos pulmonares de aspecto indeterminados sin variaciones significativas.